Informe de TC de tórax
Hallazgos: Árbol tráqueo-bronquial principal permeable. Bronquio traqueal superior derecho rudimentario, asociado a un pequeño lobulo accesorio. Grandes vasos mediastínicos de trayecto normal. Arteria pulmonar dilatada, mide 33 mm medida a nivel de su bifurcación. Aorta con calcificaciones parietales. Pulmones bien insuflados, con áreas en vidrio esmerilado parchadas peribronquiales ubicadas principalmente en los segmentos inferiores de los lóbulos superiores y lóbulos inferiores. En los segmentos laterales y posteriores del LID se observa un área de mayor atenuación en vidrio esmerilado, asociada a engrosamiento septal interlobulillar e intersticial intralobulillar. También se observan imágenes quísticas aisladas, de hasta 5 mm. Nódulos pulmonares de hasta 3 mm. No se observa derrame pleural. No se observa linfonodos mediastínicos aumentados de tamaño. Corazón de tamaño normal. Divertículo esofágico ubicado en la región dorsal del tercio superior. Hernia hiatal por deslizamiento, con parte del fondo gástrico ascendido al tórax. Acuñamiento vertebral de T12.
Impresión: Los hallazgos identificados en el parénquima pulmonar, pudieran estar en el contexto de un proceso infeccioso. Signos de hipertensión pulmonar. Nódulos pulmonares de aspecto indeterminado. Divertículo esofágico, hernia hiatal.